Hallazgos: Vía aérea principal permeable. Neumotórax a derecha moderado, con tubo pleural instalado. Escaso enfisema de partes blandas en zona de inserción del tubo pleural. Estructuras del mediastino en línea media. No se demostró bulas subpleurales. No se observan nódulos pulmonares mayores a 4 mm de diámetro. Atelectasia subsegmentaria basal izquierda. Corazón de tamaño normal. Grandes vasos mediastínicos de trayecto y calibre normal. el tronco de la arteria pulmonar mide 20 mm, y la aorta ascendente mide 25 mm. No se observan linfonodos mediastínicos de más de 10 mm. No se identifican lesiones destructivas óseas.
Impresión diagnóstica: Moderado neumotorax derecho. Atelectasia basales.